Informe de TC de tórax
Hallazgos: Adecuado contraste de la arteria pulmonar y sus ramas, no se observa defectos de llenado sugerentes de trombos. Tronco de la arteria pulmonar de calibre normal. Corazón de tamaño normal, no se observa derrame pericárdico. Aorta torácica permeable y de calibre normal, como variante anatómica la arteria vertebral izquierda nace del arco aórtico. Atelectasias bibasales. No se observa derrame pleural ni neumotórax. Tampoco se observaron adenopatías. Vía aérea principal permeable, secreciones en el lumen de la tráquea. No se observa condensaciones ni nódulos de carácter sospechoso. Catéter central periférico derecho con extremo distal insinuado en aurícula derecha. Sin lesiones óseas de carácter agresivo. Mínimo enfisema de partes blandas en el epigastrio.
Impresión diagnóstica: Sin evidencia de tromboembolismo pulmonar. Atelectasias bibasales.